Descripción de hallazgos: Examen técnicamente adecuado, con buena opacificación de la arteria pulmonar y sus ramas. No han aparecido defectos de llene en el árbol arterial pulmonar compatibles con trombos. Tronco de la arteria pulmonar mide 30 mm de diámetro, sin cambios. Cámaras cardiacas se mantienen de tamaño conservado, con relación VD/VI < 1. Grandes vasos mediastínicos de trayecto y calibre conservados. No se observan linfonodos mediastínicos aumentados de tamaño. Superficies pleurales y pericardio se mantienen sin alteraciones. Árbol traqueo-bronquial principal permeable. Pulmones adecuadamente insuflados. Las opacidades pulmonares parcheadas en vidrio esmerilado actualmente han progresado a un patrón más condensante, presentando múltiples focos de condensación pequeños bilaterales, con compromiso de todos los lóbulos pulmonares, mayor a derecha. Esqueleto torácico sin lesiones traumáticas ni infiltrativas evidentes.
Impresión: Examen sin evidencias de tromboembolismo pulmonar. Neumonía multifocal con patrón típico de COVID-19, con progresión del patrón condensante. Resto del estudio sin cambios significativos.